TOMOGRAFÍA COMPUTADA DE TÓRAX

DESCRIPCIÓN DE HALLAZGOS:
Se realiza adquisición helicoidal desde los ápices a las bases pulmones posterior a la administración de medio de contraste. Se obtiene adecuada opacificación de arteria pulmonar y sus ramas hasta el nivel segmentario. No se observa defectos de llene sugerentes de tromboembolismo pulmonar. Corazón de tamaño normal. No se observa desviación del septo interventricular. Relación VD/VI es menor a 1. El tronco de la arteria pulmonar mide 21 mm, a nivel de la bifurcación. No observo adenopatías mediastínicas. En el parénquima pulmonar no se identifican focos de condensación ni nódulos. No observo derrame pleural ni neumotórax. Fractura con signos de consolidación a nivel del tercer y cuarto arco costal anterior derecho.

IMPRESIÓN:
Examen sin evidencias de tromboembolismo pulmonar actual. Fractura con signos de consolidación a nivel del tercer y cuarto arco costal anterior derecho.